TC DE TÓRAX
HALLAZGOS: Vía aérea principal permeable. No se observan imágenes de condensación. Opacidad nodular en vidrio esmerilado en el segmento apicoposterior del lóbulo superior izquierdo de 5 mm. No se observa derrame pleural. Grandes vasos mediastínicos de calibre normal. Corazón de tamaño normal. Calcificaciones en arterias coronarias. Linfonodos mediastínicos de tamaño conservado. Hernia diafragmática posterior bilateral con contenido adiposo. Imágenes focales hepáticas hipodensas de aspecto quístico, la mayor en el lóbulo izquierdo de 33 mm.
IMPRESIÓN: Pequeña opacidad en vidrio esmerilado en el LSI inespecífica. Ateromatosis cálcica de arterias coronarias.